Informe de TC de tórax

Descripción de hallazgos:
Vía aérea central y bronquios principales permeables. En el segmento basal medial del lóbulo inferior derecho se observan bronquiectasias quísticas y varicosas, algunas de paredes engrosadas, formando pequeños conglomerados. Algunas de ellas presentan impactaciones mucosas que no presentan cambios significativos respecto a examen anterior. En el segmento basal posterior izquierdo se observan bronquiectasias cilíndricas y quísticas, algunas de paredes engrosadas también con impactación mucosa, sin cambios respecto a examen previo. Adyacentes a las bronquiectasias basales izquierdas se visualizan focos en vidrio esmerilado de distribución peribronquiolar, sin cambios. No se observan nódulos pulmonares. Grandes vasos mediastínicos de configuración y calibre normales. No se observan linfonodos hiliares mediastínicos aumentados de tamaño. Corazón de tamaño normal. Pericardio sin alteraciones. Incidentalmente se observa un nódulo tiroideo derecho de 15mm.

Impresión diagnóstica:
Bronquiectasias bilaterales en ambas bases pulmonares sin cambios respecto a examen anterior. Nódulo tiroideo derecho.